TC de tórax

Descripción de hallazgos:
Árbol traqueo-bronquial principal permeable. Pequeño traqueocele postero-lateral derecho de 4 mm con contenido aéreo. No se observan focos de condensación ni nódulos pulmonares mayores a 4 mm. Resolución de las opacidades en vidrio esmerilado bilaterales visualizadas en estudio anterior. Tenue opacidad focal mal delimitadas con atenuación en vidrio esmerilado en el segmento basal posterior izquierdo, inespecífica Atelectasias subsegmentarias en ambas bases pulmonares. Quiste del espacio aéreo de 11 mm en segmento anterior del LSD, de paredes finas, sin cambios respecto a estudio previo. Superficies pleurales y pericardio sin alteraciones. Corazón de tamaño normal. Grandes vasos mediastínicos de trayecto y calibre normales. Ateromatosis aortica y coronaria. Linfonodos hiliares y mediastínicas de tamaño normal. Esófago dilatado. Esqueleto torácico sin lesiones. En las zonas visibles del abdomen se visualizan clips quirúrgicos en el lecho vesicular.

Impresión:
Tenue opacidad focal en vidrio esmerilado en el lóbulo inferior izquierdo, inespecífica. Dilatación del esófago en relación a su enfermedad de base. Ateromatosis calcificada aorto-coronaria.